Informe de TC de tórax

Hallazgos:
Árbol traqueo-bronquial principal permeable. No se observa imágenes de condensación. Nódulo triangular de 4 mm en el segmento superior del LID (imagen 127), adyacente a la cisura, posiblemente linfonodo intrapulmonar, sin variaciones de tamaño. No se observan nuevos nódulos. No se identifica derrame pleural ni pericárdico. Corazón de tamaño normal. Grandes vasos mediastínicos de trayecto y calibre normales. No se observa linfonodos mediastínicos aumentados de tamaño. Esqueleto torácico sin lesiones traumáticas ni infiltrativas evidentes. Reservorio de quimioterapia en el espesor del tejido celular subcutáneo en región pectoral derecha, con extremo distal del catéter en vena cava superior.

Impresión diagnóstica:
Examen sin signos de diseminación intratorácica de primario conocido.